TOMOGRAFÍA COMPUTADA DE TÓRAX

DESCRIPCIÓN DE HALLAZGOS:
Cánula de traqueostomía bien posicionada. Tráquea y bronquios principales permeables. Alteración difusa de la arquitectura pulmonar caracterizada por opacidad reticular fina, aumento de la densidad en vidrio esmerilado, quistes subpleurales y pequeñas áreas de panalización, de distribución preferente basal. Respecto a tomografía previa (29 abril) ha disminuido componente de relleno alveolar, especialmente en lóbulos inferiores. Escasas burbujas de neumomediastino prevascular, aorta torácica de calibre normal, con moderada calcificación del arco. Moderada calcificación coronaria. Moderada calcificación de la válvula aórtica. Dilatación del tronco de arteria pulmonar a 32 mm. Sonda enteral por esófago torácico con extremo distal en estómago. Derrame pleural bilateral laminar. Pericardio fino, sin derrame.

IMPRESIÓN DIAGNÓSTICA:
Enfermedad pulmonar difusa fibrosa de patrón no consistente con UIP. Mínimo derrame pleural. Ateromatosis aortocoronaria.